TC de tórax

Hallazgos:
Árbol traqueo-bronquial principal permeable. Pulmones sin imágenes de condensación ni nódulos de carácter sospechoso. Retículo periférico con gradiente ápico-basal, asociado a algunas bronquiolectasias por tracción y leve vidrio esmerilado, sin panalización. No se observa derrame pleural. Corazón de tamaño normal. Pericardio fino. Calcificaciones coronarias tenues. Grandes vasos mediastínicos de trayecto y calibre normales. Ateromatosis parcialmente calcificada de troncos supraaórticos, arco aórtico y aorta descendente. Adenopatía paratraqueal inferior derecha de 10 mm. Pequeña lesión nodular hipodensa de 4 mm en el lóbulo tiroideo izquierdo. No se observa lesiones óseas traumáticas ni infiltrativas del esqueleto torácico.

Impresión:
Signos de enfermedad pulmonar difusa con elementos de fibrosis, con patrón de posible UIP. Adenopatía paratraqueal derecha, inespecífica. Ateromatosis aortocoronaria. Pequeño nódulo tiroideo izquierdo.